Informe de TC de tórax
Hallazgos: Árbol tráqueo-bronquial principal permeable. Se observa tenue opacidad reticular subpleural mayor en las bases, con algunas bronquiectasias por tracción principalmente en la base izquierda. No se observan focos de condensación ni nódulos sospechosos. Además se observa un tenue patrón en mosaico mayor en las bases que estaba presente también previamente, hallazgo que se observa en casos de hipertensión pulmonar. Leve edema intersticial. Superficies pleurales sin alteraciones. Corazón aumentado de tamaño. Tronco de la arteria pulmonar aumentado de diámetro, mide aproximadamente 34 mm. Calcificaciones parietales en el arco aórtico, troncos supraaórticos y coronarias. Leve derrame pericárdico. Linfonodo paratraqueal inferior derecho aumentado de tamaño, de 10 mm. No se observan lesiones óseas torácicas destructivas.
Impresión: Signos de hipertensión pulmonar severa. Cardiomegalia. Leve derrame pericárdico Leves cambios fibrosos basales. Ateromatosis aorto-coronaria.